TOMOGRAFÍA COMPUTADA DE TÓRAX

HALLAZGOS:
Árbol traqueobronquial principal permeable. Algunas bronquiectasias cilíndricas bibasales. No se identifican focos de condensación. Tenue opacidades lineales irregulares en las regiones posteriores de los lóbulos inferiores que persisten con el paciente en prono. No se observan bronquiectasias por tracción. Nódulo en vidrio esmerilado de 8 mm en segmento superior del lóbulo inferior izquierdo, con un área central de mayor densidad de 2 mm (imagen 168). Trazas de enfisema centrolobulillar. Pequeños nódulos de hasta 5 mm de aspecto benigno. Bandas atelectásicas basales izquierdas. Superficies pleurales sin alteraciones. Cavidades cardíacas de tamaño normal. Pericardio fino. Grandes vasos mediastínicos de trayecto calibre normal. El tronco de la arteria pulmonar mide 28 mm. Leve ateromatosis aórtica y subclavia izquierda. No se observan adenopatías hiliares o mediastínicas mayores 10 mm. Esófago distendido, con líquido y aire en su interior. Pared de grosor conservado. Esqueleto visibles sin lesiones de aspecto agresivo. Leve aumento la atenuación del parénquima hepático.

IMPRESIÓN DIAGNÓSTICA:
Tenues opacidades lineales irregulares posteriores bilaterales que podrían estar en contexto de una enfermedad intersticial inicial. Nódulo en vidrio esmerilado del lóbulo inferior izquierdo, que se sugiere controlar (6-12 meses) Bronquiectasias cilíndricas basales Leve ateromatosis aórtica y subclavia izquierda.